TC de tórax
Descripción de hallazgos: Tráquea y bronquios principales permeables. No se observan imágenes de condensación. En comparación al estudio previo se observa aumento del componente de fibrosis, caracterizado por reticulo con bronquiolectasias por tracción. Persiste el patron en mosaico y densidades centrolobulillares. La distribución de las lesiones es central y periférica, sin un gradiente definido en el eje craneo caudal. Nódulo sólido no calcificado de 3 mm en el segmento ápico-posterior del lóbulo superior izquierdo, sin cambios respecto a estudio previo. Material de sutura en la periferia del lóbulo superior derecho asociado a cambios post quirúrgicos pleuro-pulmonares adyacentes, sin cambios. No se observa derrame pleural ni neumotórax. Grandes vasos mediastínicos de calibre y trayecto normales, con placas de ateroma aórticas parietales calcificadas. Corazón de tamaño normal. Mínimo derrame pericárdico. Linfonodos mediastínicos paratraqueales superiores e inferiores, paraaórticos y subaórticos, todos menores a 10 mm de diámetro menor, pero de mayor tamaño en relación a control previo. Clips quirúrgicos en el lecho vesicular. Calcificaciones redondeadas en relación al músculo subescapular derecho, de hasta 5 mm.
Impresión: Control de enfermedad pulmonar intersticial difusa, con aumento del componente de fibrosis. La combinación de fibrosis, densidades centrolobulillares y mosaico es sugerente de neumonitis por hipersensibilidad. Aumento de tamaño de linfonodos mediastínicos. Cambios post quirúrgicos pleuro-pulmonares en relación al lóbulo superior derecho. Ateromatosis cálcica aórtica.